HALLAZGOS:
Arbol traqueo bronquial principal permeable. Grandes vasos mediastínicos sin alteraciones salvo algunas placas calcificadas en las paredes aórticas. No se observa linfonodos mediastínicos aumentados de tamaño. Pequeños nódulos pulmonares visibles ya en Tomografías computadas previas, sin cambios. Derrame pleural bilateral de moderada cuantía. Ha disminuido en relación a TAC previo del 11-06-2010.

IMPRESIÓN:
Nodulos pulmonares de naturaleza indeterminada, sin cambios con respecto a exámenes previos. Derrame pleural bilateral en regresión.